Tomografía computada de tórax

Descripción de hallazgos:
Árbol tráqueo-bronquial principal permeable. Disminución de tamaño de la condensación en el segmento apical del lóbulo superior derecho, así como también de las opacidades en vidrio esmerilado peribroncovasculares en el lóbulo medio, lóbulo superior izquierdo e inferior derecho. Han aumentado de tamaño las condensaciones peribroncovasculares en segmento superior del lóbulo inferior y apicoposterior del lóbulo superior a izquierda, con esmerilado adyacente y engrosamiento septal en el lóbulo superior izquierdo. Derrame pleural leve bilateral de similar cuantía, asociado a atelectasias bibasales. Leve disminución de tamaño de los linfonodos mediastínicos. Resto del estudio sin cambios significativos.

Impresión diagnóstica:
Neumonía multifocal bilateral en evolución, con las características descritas. Resto sin cambios.